Tomografía computada de tórax

Hallazgos:
Árbol traqueobronquial principal permeable. No se identifican focos de condensación ni nódulos pulmonares sospechosos. No se observa derrame pleural ni pericárdico. Grandes vasos mediastínicos de calibre y trayecto conservados. Corazón de tamaño normal. No se observan adenopatías mediastínicas. Esqueleto torácico sin evidencia de lesión traumática o destructiva.

Impresión:
Examen sin hallazgos patológicos.